Tomografía computada de tórax

Descripción de hallazgos:
Vía aérea principal permeable. No se observa focos de condensación ni nódulos pulmonares. Escasos focos de vidrio esmerilado de predominio en los segmentos basales posteriores, compatibles con fenómenos hipoventilatorios. Superficie pleural lisa, sin alteraciones. Grandes vasos mediastínicos permeables y de calibre normal. Corazón de tamaño normal. Calcificación en arteria coronaria DA. No se observa derrame pericárdico. Linfonodos mediastínicos normales, de tamaño conservado. Reservorio subcutáneo pectoral derecho, con extremo distal del catéter en vena cava superior. No se observan lesiones óseas agresivas.

Impresión:
Examen sin signos de diseminación intratorácica. Restos sin cambios.